TC de tórax
Hallazgos: Examen técnicamente adecuado, con buena opacificación de la arteria pulmonar y sus ramas. No se observan defectos de llene en el árbol arterial pulmonar compatibles con trombos. Tronco de la arteria pulmonar de 24 mm de diámetro. Corazón de tamaño conservado, con relación VD/VI < 1. Aumento de grosor de las paredes del VI. Calcificaciones en arterias coronarias. Derrame pericardico de moderada cuantía. Placas de ateroma mixtas parietales aórticas y en troncos supraaórticos y leve dilatación fusiforme de la aorta descendente a nivel diafragmático hasta 35 mm, Árbol tráqueo-bronquial principal permeable, con engrosamiento bilateral de las paredes bronquiales, mayor a izquierda. Marcado ascenso del hemidiafragma izquierda. Enfisema pulmonar paraseptal y centrolobulillar bilateral, de predominio apical. Foco de condensación parcial y atelectasia del lóbulo inferior izquierdo. Extensa masa sólida de contornos irregulares y límites mal definidos, ubicada en la región central del lóbulo superior del pulmón izquierdo, que se extiende hasta la superficie plural del segmento apicoposterior de dicho lóbulo con algunas cavitaciones y rodeada de un halo en vidrio esmerilado, compromete sus estructuras broncovasculares y también se extiende al mediastino anterior y medio, donde contacta la confluencia venosa yugulosubclavia izquierda, el pericardio y envuelve la aorta ascendente en más de un 50% de su perímetro. Algunos nódulos sólidos y opacidades nodulares pulmonares bilaterales, siendo el de mayor tamaño de 8 mm (imagen 78), ubicado en el segmento apical del lóbulo superior derecho. Derrame pleural laminar izquierdo. Múltiples adenopatías supraclaviculares, mamarias y axilares izquierdas, prevasculares, paratraqueales superiores e inferiores derechas, hiliares bilaterales, subcarinales, retrocurales, paracardiacas, periesofágicas y retroperitonales, de hasta 34 mm en la región supraclavicular izquierda y algunas calcificadas en la región hiliar izquierda. Múltiples lesiones focales hepáticas hipodensas, de hasta 58 mm en el lóbulo izquierdo. Imagen nodular en la cola del páncreas de 31 mm. Bazo aumentado de tamaño hasta 15 cm de diámetro mayor, con una lesion focal hipodensa de 29 mm. Nódulos sólidos suprarrenales bilaterales, el mayor a izquierda de 51 mm. Imágenes focales renales izquierdas de hasta 28 mm. Nódulo sólido omental izquierdo de 16 mm. Fractura conminuta del tercio medio de la clavícula derecha, posiblemente en hueso patológico.
Impresión diagnóstica: Examen sin evidencias de tromboembolismo pulmonar. Masa sólida pulmonar central izquierda y mediastínica de aspecto neoplásico según lo descrito. Adenopatías axilares, supraclaviculares, mediastínicas, retroperitoneales e hiliares bilaterales. Foco de condensación en LII y derrame pleural laminar izquierdo. Nódulos pulmonares bilaterales de naturaleza indeterminada. Lesiones focales hepáticas y esplénica y nódulos pancreático y suprarrenales bilaterales compatibles con implantes secundarios. Enfisema pulmonar. Leve dilatación de la aorta descendente. Ateromatosis cálcica aórtica, de troncos supraaórticos y de arterias coronarias. Leve hipertrofia del VI. Moderado derrame pericárdico.